TC DE TÓRAX

HALLAZGOS:
Vía aérea principal permeable. Bronquio traqueal para el lóbulo superior derecho. Extenso enfisema pulmonar paraseptal y centrolobulillar. Bronquiectasias y bronquiolectasias por tracción en el lóbulo superior izquierdo, lóbulo medio y lóbulos inferiores. Extenso relleno alveolar mal delimitado que compromete la língula, la periferia de los segmentos apicoposterior y anterior del lóbulo superior izquierdo, los segmentos basales de los lóbulos inferiores y el segmento lateral del lóbulo medio; en relación a bulas del lóbulo inferior derecho se observa algunos niveles lìquido-aéreos. No se identifica derrame pleural. Aumento de calibre del tronco de la arteria pulmonar, mide 33 mm. Aorta torácica de calibre conservado, con extensas calcificaciones parietales y en los troncos supraaórticos. Corazón levemente aumentado de tamaño. Calcificación del anillo mitral y extensas calcificaciones en arterias coronarias. Linfonodos mediastínicos de tamaño normal. Tiroides nodular. Esqueleto torácico sin lesiones infiltrativas. Secuelas de fracturas de tercer y cuarto arcos costales anteriores izquierdos. Quistes renales derechos, uno con calcificación periférica de 21 mm.

IMPRESIÓN:
Extensos focos de relleno alveolar bilaterales, que pueden ser de origen inflamatorio - infeccioso o neoplásico. Severo enfisema y signos de fibrosis pulmonar. Dilatación del tronco de la arteria pulmonar, que puede corresponder a hipertensión pulmonar. Ateromatosis aortocoronaria.